HALLAZGOS: Árbol traqueo-bronquial principal permeable. Pulmones parcialmente insuflados. El parénquima pulmonar es parcialmente evaluable debido a gran artefacto de movimiento, en esta condiciones impresiona existir engrosamiento septal de predominio basal bilateral, asociado a moderado derrame pleural bilateral. Atelectasia pasivas bibasales. Severa cardiomegalia, con defecto de llene sugerente de trombo intracavitario a nivel del ventrículo izquierdo. Grandes vasos mediastínicos de trayecto y calibre normales. Se observan defectos de llene parciales en la arteria para el lóbulo inferior derecho, asociado a aparente opacidad en cuña de base pleural basal derecha. No se observan linfonodos mediastínicos aumentados de tamaño. Esqueleto torácico sin lesiones.
IMPRESIÓN: Los hallazgos descritos a nivel del parénquima pulmonar, pueden estar en el contexto de edema pulmonar inicial. Moderado derrame pleural bilateral. Atelectasia pasivas bibasales. Severa cardiomegalia, con rombo intracavitario en el ventrículo izquierdo. Signos de tromboembolismo pulmonar en la arteria para el lóbulo inferior derecho, asociado a opacidad de base pleural basal derecha que puede corresponder a un área de isquemia pulmonar.